Hallazgos: Adecuado contraste de arteria pulmonar y ramas principales. No se observa defectos de llene sugerentes de trombos. Arteria pulmonar mide 26 mm en el tronco. Corazón levemente aumentado de tamaño en forma global, con una relación ventrículo derecho - ventrículo izquierdo menor de 1. No se observa derrame pericárdico. Aorta permeable, con una pequeña dilatación sacular a nivel del ductus, variante anatomica. Linfonodos hiliares y mediastínicos de tamaño normal. Vía aérea central permeable. Leve derrame pleural derecho asociado a atelectasia parcial del lóbulo inferior ipsilateral. Engrosamiento septal en lóbulo medio y lóbulo superior derecho, que puede traducir edema intersticial. Escaso enfisema paraseptal en lóbulos superiores. No se observa neumotórax.
Impresión: Examen sin evidencias de tromboembolismo pulmonar. Leve derrame pleural derecho asociado a atelectasia parcial del lóbulo inferior. Cardiomegalia leve. Enfisema pulmonar leve.